Informe de TC de tórax

Hallazgos:
Vía aérea central permeable. Ocupación de algunos bronquiolos en lóbulo inferior derecho. Extensos focos de condensación que compromete todo el lóbulo inferior derecho y parcial de segmentos declives del lóbulo inferior izquierdo. En el resto de los segmentos pulmonares se observan extensas opacidades en vidrio esmerilado y engrosamiento septal, asociado a pequeños focos de condensación de predominio peribroncovascular, predominantemente en porciones declives. Enfisema paraseptal sustancial con algunas bullas de hasta 20 mm en ápice izquierdo y leve enfisema centroacinar. Leve derrame pleural derecho y laminar izquierdo. Corazón de tamaño normal. Calcificaciones coronarias. No se observa derrame pericárdico. Grandes vasos mediastínicos de trayecto calibre normales. Placas de ateroma cálcica aórticas y de troncos supraaórticos. Dilatación esofágica con abundante contenido líquido. Adenopatías paratraqueales inferiores derechas de hasta 11 mm, infracarinales de hasta 12 mm, prevascular de 8 mm, e hiliares bilaterales de hasta 11 mm. Fractura del manubrio esternal no desplazada, parcialmente consolidada y con esclerosis reactiva.

Impresión:
Extensa neumonía multilobar asociada a adenopatías mediastínicas e hiliares de aspecto reactivo y leve derrame pleural bilateral. Por su distribución es concordante con etiología aspirativa. Dilatación esofágica con contenido líquido endoluminal. Moderado enfisema pulmonar. Ateromatosis aortocoronaria y de troncos supraaórticos. Fractura no desplazada del manubrio esternal asociada a esclerosis reactiva.